TC DE TÓRAX
HALLAZGOS: En el lóbulo inferior derecho se observa una masa de contornos irregulares y espiculados, de aproximadamente 9 cm en su eje mayor (medido en el plano sagital). El mayor componente de esta masa se sitúa en el segmento superior extendiéndose hacia los segmentos basales y el hilio donde envuelve parcialmente el bronquio intermedio y amputa los bronquios segmentarios basal medial y posterior. La pared posterior del bronquio intermedio se observa engrosada así como la pared posterior del bronquio fuente derecho y bronquio lobar superior derecho, con disminución de calibre de éstos, particularmente del bronquio del lóbulo superior. Aumento de grosor del intersticio axial y periférico en el lóbulo superior derecho, lóbulo medio y lóbulo inferior derecho compatible con linfangitis carcinomatosa. En mediastino medio se observa linfonodos paratraqueales, subcarinales y aortopulmonars aumentados de tamaño (se compara con examen del 2009). Las adenopatias subcarinales miden aproximadamente 2,6 cm de diámetro. Adenopatía en mediastino anterior de 15 mm de diámetro. Adenopatias hiliares bilaterales. A izquierda una imagen de adenopatía de 2.9 cm de diámetro, amputa el bronquio del segmento lingular. Derrame pleural de moderada cuantía derecha. Calcificaciones en arterias coronarias. Abundantes placas cálcicas en las paredes aórticas. Derrame pericárdico laminar.
IMPRESIÓN DIAGNÓSTICA: Lesión neoplásica del lóbulo inferior derecho con amputación de bronquios segmentarios del lóbulo inferior. Signos sugerentes de linfangitis carcinomatosa en el pulmon derecho. Adenopatías mediastínicas e hiliares ipsi y contralaterales a la lesión pulmonar.